Informe de TC de tórax
Hallazgos: Árbol tráqueo-bronquial principal permeable. Grandes vasos mediastínicos de trayecto y calibre normal. Nódulo mediastínico superior izquierdo de 18 mm adyacente a la carótida izquierda, de contornos bien delimitados y estructura heterogénea con el uso de contraste. Contacta íntimamente con la pared de la carótida sin existir un plano de clivaje claro con ésta estructura en algunos cortes. Pulmones bien insuflados, sin imágenes de condensación. Pequeño nódulo pulmonar en relación a la cisura izquierda, sin cambios con respecto a estudio previo. No se observa derrame pleural. No se observa linfonodos mediastínicos aumentados de tamaño. Corazón de tamaño normal.
Impresión: El nódulo mediastínico descrito corresponde a tejido tiroideo remanente o una metástasis ganglionar.